TOMOGRAFÍA COMPUTADA DE TÓRAX
DESCRIPCIÓN DE HALLAZGOS: Árbol traqueobronquial principal permeable. Múltiples cicatrices lineales con material de sutura en ambos campos. Contorno nodular de 6 mm en relación a cicatriz en lóbulo inferior derecho (imagen 158). Nódulo de 10 mm adyacente a cicatriz en lóbulo inferior izquierdo (imagen 177). Dada la distorsión quirúrgica no es posible realizar comparación directa de los nódulos descritos con el estudio previo. No hay derrame pleural ni pericárdico. No hay adenopatías mediastínicas. Reservorio subcutáneo en pared torácica superior izquierda con extremo de catéter en la vena cava superior. Corazón y vasos mediastínicos de calibre y trayecto normal. No hay lesiones óseas destructivas.
IMPRESIÓN DIAGNÓSTICA: Nódulos en ambos lóbulos inferiores, en el contexto son sospechosos de localizaciones secundarias.